Informe de TC de tórax

ANTECEDENTES CLINICOS: Ca recto en tratamiento QMT + Rd Hallazgos Se cuenta con examen previo de septiembre 2009 para comparar. Tráquea y bronquios fuentes de calibre normal, permeables. No se identifican linfonodos mediastínicos, hiliares ni axilares aumentados de tamaño. Corazón de tamaño normal. Como variante anatómica, se observa un doble arco aórtico, que impresiona determinar discreta compresión sobre el aspecto posterolateral derecho del esófago. Volúmenes pulmonares copnservados. No se han aparecido nódulos, masas ni opacidades en vidrio esmerilado en el parénquima. No hay derrame pleural. Tampoco se evidencian lesiones óseas.

Impresión diagnóstica:
Examen sin evidencias de diseminación macroscópica intratorácica de neoplasia primaria conocida.